TC de tórax
Hallazgos: Árbol tráqueo-bronquial principal permeable. Grandes vasos mediastínicos de trayecto y calibre normal. Pulmones bien insuflados, sin imágenes de condensación. Numerosos nódulos bilaterales de predominio perilinfático y en lóbulos superiores sin cambios. Área de confluencia nodular en segmento apical del lóbulo superior derecho e izquierdo sin cambios. Enfisema paraseptal bilateral sin cambios con respecto a examen previo. No se observa derrame pleural. Linfonodos hiliares y mediastínicos aumentados de tamaño sin cambios. Corazón de tamaño normal.
Impresión diagnóstica: Hallazgos compatibles con neumoconiosis. Enfisema pulmonar. Nódulos pulmonares y adenopatías mediastínicas sin cambios al comparar con estudios previos.